Informe de TC de tórax
Descripción de hallazgos: Múltiples nódulos pulmonares bilaterales (a lo menos 30), la mayoría de ellos cavitados, de distribución central y periférica. Algunos de ellos tienden a confluir a nivel de los segmentos basales derechos, midiendo hasta 4,8 cm. de diámetro mayor y contactando los bronquios segmentarios basal anterior y lateral derecho. A izquierda el mayor de ellos se identifica a nivel parahiliar midiendo hasta 3,5 cm. Tráquea de calibre conservado. El resto del árbol traqueal presenta un significativo engrosamiento concéntrico e irregular de sus paredes, predominantemente en relación a los bronquios centrales, especialmente para los segmentos basales, donde su calibre varía con algunas áreas estenóticas alternadas con otras de mayor diámetro. No se observa derrame pleural. No se observa linfonodos mediastínicos aumentados de tamaño. Grandes vasos mediastínicos de trayecto y calibre normal, con algunas placas calcicas parietales en arco aortico. Corazón de tamaño normal.
Impresión: Hallazgos tomográficos compatibles con compromiso pulmonar y bronquial de granulomatosis de Wegener.